TC de tórax
Descripción de hallazgos: Aorta torácica de calibre normal en todos sus segmentos, con diámetro máximo en aorta ascendente de aproximadamente 28 mm. No se identifican imágenes sugerentes de disección ni hematomas intramurales. Troncos vasculares supraaórticos permeables y de calibre normal. Como variante la carótida común izquierda nace del tronco arterioso braquiocefálico derecho. No se observan arterias bronquiales dilatadas. Tronco de la arteria pulmonar de calibre normal. Vía venosa central derecha, con extremo distal en vena cava superior. Vía aérea principal permeable. Persiste el engrosamiento de las paredes bronquiales. Respecto a estudio previo han aparecido numerosos focos de opacidad en vidrio esmerilado bilaterales de hasta 20 mm en ambos lóbulos superiores. Evaluación del parénquima pulmonar hacia ambos campos pulmonares inferiores limitada por artefacto de movimiento en este contexto no se observa focos de condensación. Bandas atelectásicas bibasales. Se ha agregado agregado leve derrame pleural bilateral. Leve cantidad de líquido pericárdico, sin cambios. Corazón de tamaño normal, con calcificaciones en arterias coronarias. No se observan adenopatías mediastínicas. Múltiples imágenes hipodensas en cuerpos vertebrales, esternón, escápulas y algunos arcos costales izquierdos, sin variación.
Impresión: Han aparecido numerosos focos en vidrio esmerilado bilaterales que dado antecedentes pueden corresponder a focos de hemorragia alveolar. Se ha agregado leve derrame pleural bilateral. Resto del estudio sin cambios.